TC DE TÓRAX

HALLAZGOS:
Examen técnicamente adecuado, con suficiente opacificación de la arteria pulmonar y sus ramas. Tronco de la arteria pulmonar mide 29 mm. No se identifica defectos de llene luminales sugerentes de trombos en la arteria pulmonar ni en sus ramas lobares y segmentarias. Pericardio sin alteraciones. Corazón de tamaño normal. Relación VD - VI menor a 1. Tráquea y bronquios principales permeables. Leve dilatación bronquial central a derecha. No se observa focos de condensación. No se identifica nódulos pulmonares sospechosos. Ascenso del hemidiafragma izquierdo con atelectasia de la mayor parte del lóbulo inferior izquierdo. Mínimo derrame pleural izquierdo. No se observa derrame pleural derecho. Restantes vasos mediastínicos de calibre y trayecto normales. Ateromatosis aórtica. Linfonodos mediastínicos e hiliares menores a 10 mm, algunos en hilio derecho con calcificaciones gruesas. No se observa lesiones óseas destructivas. Sonda enteral con extremo distal en la unión de éste esofágica.

IMPRESIÓN:
Examen sin evidencias de tromboembolismo pulmonar. Ateromatosis aórtica.